Informe de TC de tórax

Hallazgos:
Árbol traqueo-bronquial principal permeable. Pulmones sin imágenes de condensación. Estabilidad en los nódulos pulmonares de hasta 3 mm visualizados en examen previo en el segmento apicoposterior del LSI (imagen 38, 43, 104). No se observa derrame pleural. Corazón de tamaño normal. Calcificación en el anillo mitral. Grandes vasos mediastínicos de trayecto y calibre normales. No se observa linfonodos mediastínicos aumentados de tamaño. Nódulo mamario derecho calcificado de 15 mm otra pequeñas calcificaciones mamarias derechas. Han aparecido fracturas no desplazadas del tercer y cuarto arco costales anteriores derechos, la del tercer arco con un pequeño componente de partes blandas asociado; la estructura ósea de las costillas fracturas impresiona alterada.

Impresión:
Estabilidad de los pequeños nódulos pulmonares izquierdos. Fracturas costales anteriores derechas, aparentemente en hueso patológico.